Tomografía computada de tórax

Hallazgos:
Hipertensión pulmonar de causa no conocida, CIA ¿ostium secundum?. No se cuenta con exámenes previos. Hallazgos. Adecuado contraste de la arteria pulmonar y sus ramas. Acentuada dilatación de la arteria pulmonar y sus ramas, el tronco pulmonar mide 48 mm. Defectos de llenado hipodensos excéntricos en la rama derecha de la arteria pulmonar, con extensión a las ramas lobares, especialmente a la rama para el lóbulo inferior, otros defectos más pequeños en la rama para el lóbulo inferior izquierdo periféricos. No se observa defecto de llenado de tipo agudo. Las ramas pulmonares segmentarias están dilatadas y tortuosas y sufren amputación brusca hacia la periferia. Corazón aumentado de tamaño por dilatación de las cámaras derechas, la pared lateral del VD mide 5,7 mm. Pequeño paso de medio de contraste a través del septo interauricular de derecha a izquierda. No se observa trombos intracavitarios. No se observa derrame pericárdico. Aorta torácica de calibre normal, con algunas calcificaciones parietales. No se observaron adenopatías. Glándula tiroides muy aumentada de tamaño, heterogénea, con nódulos bilaterales y calcificaciones y extensión endotorácica, especialmente el lóbulo derecho, lo que determina compresión de la tráquea, disminuyendo su diámetro transverso de 17 a 9 mm. Dilatación de arterias bronquiales, especialmente la arteria bronquial derecha hasta 3 mm. No se observa derrame pleural. Vía aérea principal permeable. La dilatación de la arteria pulmonar derecha indeterminada colapso hasta 3 mm del diámetro anteroposterior del bronquio fuente derecho y del bronquio para el lóbulo superior derecho. No se observa focos de condensación. Tampoco nódulos de morfología sospechosa. Tenue patrón de atenuación en mosaico pulmonar bilateral. Sin lesiones óseas de carácter agresivo. Pequeños nódulos hipodensos hepáticos de aspecto quístico.

Impresión:
Hallazgos compatibles con hipertensión pulmonar secundaria a tromboembolismo pulmonar crónico, según lo descrito. Bocio nodular endotorácico.